HALLAZGOS:
Examen técnicamente adecuado, con buena opacificación de la arteria pulmonar y sus ramas. En la rama izquierda de la arteria pulmonar se identifica defecto de llene central, el cual distiende el vaso, compatible, con trombo dicho trombo se extiende hasta las ramas segmentarias anteromedial del lóbulo inferior y apicoposterior del lóbulo superior. Tronco de la arteria pulmonar de 26 mm de diámetro. Discreto aumento de tamaño del ventrículo derecho, con relación VD/VI mayor a 1. Restantes vasos mediastínicos sin alteraciones. No se observan linfonodos mediastínicos aumentados de tamaño. Superficies pleurales y pericardio sin alteraciones. Árbol traqueo-bronquial principal permeable. Pulmones sin imágenes de condensación ni nódulos sospechosos. Esqueleto torácico sin lesiones destructivas. Abundante contenido líquido en esófago torácico. Ascenso diafragmático derecho.

IMPRESIÓN DIAGNÓSTICA:
Signos tomográficos de tromboembolismo pulmonar agudo lobar y segmentario izquierdo. Leve dilatación ventricular derecha.